Informe de TC de tórax

Descripción de hallazgos:
Artefacto por movimiento respiratorio, especialmente en las bases, que disminuye la calidad de imagen. Vía aérea principal permeable. No se observa focos de condensación ni nódulos pulmonares de carácter sospechoso. Nódulo calcificado basal derecho, benigno. Tenue vidrio esmerilado parcheado en los lóbulos inferiores. No se observa derrame pleural ni adenopatías. Linfonodos calcificados mediastínicos derechos. Grandes vasos mediastínicos permeables y de calibre conservado. Placas de ateroma calcificadas y no calcificadas parietales aórticas, una de ellas no calcificada de superficie ulcerada en el arco. Corazón con aumento de tamaño de la aurícula izquierda. No se observa derrame pericárdico. Hernia hiatal por deslizamiento. Sin lesiones óseas de carácter agresivo.

Impresión diagnóstica:
Tenue vidrio esmerilado bibasal, inespecífico, pudiera ser hipoventilatorio. Ateromatosis aórtica, con placa de aspecto vulnerable en el arco. Hernia hiatal. Dilatación de aurícula izquierda.